TOMOGRAFÍA COMPUTADA DE TÓRAX
HALLAZGOS: Vía aérea principal permeable. Focos de relleno alveolar y vidrio esmerilado peribroncovasculares de predominio central en los lóbulos superiores y lóbulo medio. Leve engrosamiento septal y del intersticio axial bilateral liso. No se observa nódulos de carácter sospechoso. Derrame pleural bilateral moderado, sin signos de organización. Grandes vasos del mediastino permeables. Vena cava superior izquierda persistente, drenando en el seno coronario, como variante anatómica. No se observa vena cava superior a derecha. Aumento de calibre del tronco arteria pulmonar, mide 34 mm. Corazón de tamaño aumentado. Leve cantidad de líquido pericárdico. Linfonodos paratraqueal inferior derecho e hiliares derechos de hasta 11 mm. Clavos y tornillos de osteosíntesis en columna dorsal, con focos de osteólisis en la plataforma superior del cuerpo vertebral T6 y algunas fracturas costales posteriores y vertebrales de elementos posteriores. Varios tornillos han traspasado la cortical anterior de los cuerpos vertebrales alcanzando el mediastino posterior especialmente en los superiores, uno de ellos a 2 mm de la pared posterior de la tráquea. Líquido laminar interfascial en columna lumbar.
IMPRESIÓN: Moderado derrame pleural bilateral. Compromiso intersticio - alveolar pulmonar bilateral, que puede corresponder a edema o ser de origen inflamatorio. Dilatación del tronco arterial pulmonar sugerente de hipertensión pulmonar. Cardiomegalia. Vena cava superior izquierda persistente. Pequeñas adenopatías mediastínicas e hiliares derechas. Artrodesis de columna dorsal, según lo descrito.